INFORME DE TC DE TÓRAX
ANTECEDENTES CLÍNICOS: Úlcera subcardial. Sospecha de neoplasia gástrica. Adenopatías retroperitoneales. Pancreatitis aguda.
HALLAZGOS: Tráquea y bronquios permeables. No se observan focos de condensación o nódulos sospechosos. Quiste del espacio aéreo aislado en el pulmón derecho de 19 mm. Bandas atelectásicas subsegmentarias basales bilaterales. Derrame pleural marginal izquierdo. Aorta torácica y arteria pulmonar de calibre conservado. Corazón de tamaño normal. Aumento de densidad en el mediastino adyacente al esófago, inespecífico. No se observan adenopatías hiliares o mediastínicas. Adenopatía retrocrural de 8 mm en el eje menor. Linfonodos cervical inferior izquierdo levemente aumentada tamaño, mide 9 mm. Estructura ósea sin lesiones. Suturas metálicas esternales.
IMPRESIÓN DIAGNÓSTICA: Adenopatía retrocrural. Linfonodo cervical inferior izquierdo levemente aumentado de tamaño. Mínimo derrame pleural izquierdo.